Hallazgos:
Arbol traqueobronquial principal permeable. Persisten múltiples nódulos pulmonares bilaterales de menos de 4 mm., sin variaciones. No se observa adenopatías mediastínicas. Aorta y arteria pulmonar de calibre normal. Corazón de tamaño normal. No hay evidencias de derrame pleural ni pericárdico.

Impresión:
Pequeños nódulos pulmonares bilaterales de naturaleza indeterminada, sin variaciones..